TC de tórax

Hallazgos:
Vía aérea principal permeable. Focos de condensación y vidrio esmerilado de predominio periférico en todos los lóbulos pulmonares. Engrosamiento septal liso y engrosamiento de del intersticio axial en ambos lóbulos inferiores, mayor a derecha. Enfisema centroacinar leve. Bula subpleural de 21 mm en lóbulo medio. Granuloma calcificado en lóbulo superior izquierdo y otro periférico en el lóbulo superior derecho, sin cambios. Derrame pleural bilateral de leve cuantía. No identifico neumotórax. Cardiomegalia global, sin derrame pericárdico significativo. Clips metálicos de cirugía de revascularización miocárdica. Grandes vasos mediastínicos de trayecto y calibre normales. Calcificaciones parietales de la aorta y vasos supraaórticos. Ateromatosis arteria coronaria. No se observan adenopatías mediastínicas. Esqueleto torácico sin lesiones de aspecto agresivo. Clips metálicos en lecho vesicular.

Impresión:
Neumonía multifocal con patrón altamente sugerente de COVID 19. Derrame pleural bilateral de leve cuantía, mayor derecho. Enfisema centroacinar leve. Ateromatosis aórtica, de vasos supraaórticos y coronarias.